Descripción de hallazgos: Examen técnicamente adecuado, con buena opacificación de la arteria pulmonar y sus ramas. No se observan defectos de llene en el árbol arterial pulmonar compatible con trombos. Tronco de la arteria pulmonar de 23 mm de diámetro. Cámaras cardiacas de tamaño conservado, con relación VD/VI < 1. Aorta de calibre normal, con escasas calcificaciones parietales. Traquea y bronquios principales permeables. Focos de condensación en ambos lóbulos inferiores, a derecha de mayor extensión y a izquierda más pequeño. Ambos asociados a broncograma aéreo, engrosamiento peribronquial y a signos de bronquiolitis. El área en vidrio esmerilado en el segmento anterior del lóbulo superior derecho ha aumentado en extensión, actualmente con condensación y con nódulos centrolobulillares y en árbol en brote , con aparición numerosos nódulos de igual aspecto en el resto del parénquima pulmonar en forma difusa y bilateral. Derrame pleural bilateral, de leve mayor cuantía. No se observa derrame pericárdico. No se observan linfonodos mediastínicos ni hiliares aumentados de tamaño. Mínimo enfisema paraseptal, sin cambios.
Impresión diagnóstica: Examen sin evidencias de tromboembolismo pulmonar. Focos de condensación en ambos lóbulos inferiores y otro de reciente aparición en el lóbulo superior derecho, asociado a bronquiolitis con signos de progresión. Leve derrame pleural bilateral.